TC DE TÓRAX
HALLAZGOS: Examen técnicamente adecuado, con buena opacificación de la arteria pulmonar y sus ramas. No se observan defectos de llene en el árbol arterial pulmonar compatibles con trombos. En el segmento lateral del lóbulo medio se observa una estructura vascular ovalada, de aproximadamente 19 x 8 mm, que recibe una aferente de la arteria pulmonar de aproximadamente de 3 mm y que drena precozmente el contraste a través de la vena pulmonar del lóbulo medio directamente en la aurícula izquierda, esta vena mide 4 mm. Tronco de la arteria pulmonar de 21 mm de diámetro. Aorta permeable y de calibre normal, sin placas ateromatosas significativas. La aorta ascendente mide 39 mm. Cámaras cardiacas de tamaño conservado, con relación VD/VI < 1. Calcificaciones coronarias. No se observan linfonodos mediastínicos aumentados de tamaño. Superficies pleurales y pericardio sin alteraciones. Árbol traqueo-bronquial principal permeable. Pulmones sin imágenes de condensación ni nódulos dichos. Bandas pleuroparenquimatosas apicales bilaterales. No se observan lesiones óseas de aspecto agresivo.
IMPRESIÓN: Malformación arteriovenosa del lóbulo medio, según lo descrito, con eferente venoso pulmonar a AI. Ateromatosis coronaria.